DESCRIPCIÓN DE HALLAZGOS: Árbol tráqueo-bronquial principal permeable. Grandes vasos mediastínicos de trayecto y calibre normal. No se observa imágenes de condensación ni nódulos mayores a 4 mm. No se observa derrame pleural, pleura sin alteraciones Corazón de tamaño normal. Pericardio sin alteraciones. Grandes vasos mediastínicos de trayecto y calibre normal. No se observa linfonodos mediastínicos aumentados de tamaño. No se observa lesiones óseas.
IMPRESIÓN DIAGNÓSTICA: Examen sin hallazgos patológicos.